Tomografía computada de tórax
Hallazgos: Vía aérea central permeable. Extensas opacidades en vidrio esmerilado confluentes que comprometen todos los segmentos pulmonares, de distribución periférica y peribroncovascular, con focos condensantes periféricos principalmente en lóbulos inferiores. Nódulo calcificado en segmento apicoposterior del LSI, benigno. Superficies pleurales y pericardio sin alteraciones. Corazón de tamaño normal. Grandes vasos mediastínicos de calibre y trayecto normales. Calcificación de aspecto vascular entre la orejuela izquierda y el troco de la arteria pulmonar. Adenopatía paratraqueal inferior derecha y subcarinal de hasta 12 mm, de aspecto reactivo. No se observa lesiones óseas destructivas. Disminución de la densidad hepática en forma difusa.
Impresión: Hallazgos altamente sugerentes de Neumonía por COVID 19. Esteatosis hepática difusa.